TC de tórax
Hallazgos: Árbol traqueo-bronquial principal permeable. Algunas impactaciones mucosas de la vía aérea periférica en lóbulos superiores. Pulmones sin imágenes de condensación ni nódulos sospechosos. Atelectasias subsegmentarias del lóbulo medio. Superficies pleurales y pericardio sin alteraciones. Corazón de tamaño normal. Calcificaciones en arterias coronarias. Grandes vasos mediastínicos de trayecto y calibre normales. Placas de ateroma parcialmente calcificadas parietales en la aorta. Linfonodos paracardíacos derechos hasta 8 mm. No se observa otros linfonodos mediastínicos aumentados de tamaño. Esqueleto torácico con imagen osteoblástica en el cuerpo de T12, de aspecto no agresivo.
Impresión diagnóstica: Pequeñas adenopatías paracardíacas derechas. Ateromatosis aortocoronaria.